Descripción de hallazgos: Examen técnicamente adecuado, con buena opacificación de la arteria pulmonar y sus ramas. No se observan defectos de llene en el árbol arterial pulmonar compatibles con trombos. Tronco de la arteria pulmonar de 27 mm de diámetro. Cámaras cardiacas de tamaño conservado, con relación VD/VI < 1. Grandes vasos mediastínicos sin alteraciones. Origen común de la arteria subclavia derecha y del tronco arterial braquiocefálico, como variante anatómica. No se identifican adenopatías mediastínicas. No se observan focos de condensación ni nódulos pulmonares sospechosos. Tenues opacidades en vidrio esmerilado parcheadas en ambos campos pulmonares, con algunas zonas que podrían corresponder a atrapamiento aéreo. Atelectasias subsegmentarias bibasales, en el lóbulo basal superior del lóbulo inferior derecho y en segmento apicoposterior de lóbulo superior izquierdo. Leve derrame pleural bilateral mayor izquierda. Árbol traqueo-bronquial principal permeable. Esqueleto torácico sin lesiones destructivas.
Impresión: Examen negativo para tromboembolismo pulmonar. Leve derrame pleural bilateral mayor izquierda. Bandas atelectasicas basales bilaterales.